Hallazgos: Árbol tráqueo-bronquial principal permeable. Grandes vasos mediastínicos de trayecto y calibre normal. Pulmones bien insuflados, sin imágenes de condensación Dos nódulos pulmonares han disminuido de tamaño, uno ubicado en el segmento apical del lóbulo superior derecho que medía 5 mm y actualmente mide 3 mm y otro en el lóbulo medio que medía 3.5 mm y actualmente mide 2 mm. El resto de los nódulos no presentan variaciones. Opacidad nodular de 6 mm en el lóbulo superior izquierdo no presente en estudio anterior. Cambios quirúrgicos en el lóbulo superior izquierdo. Un nódulo pulmonar del lóbulo superior derecho que se relaciona a una estructura vascular impresiona de mayor tamaño. Su eje axial mayor es de 13 mm y medía 10 mm. No se observa derrame pleural. No se observa linfonodos mediastínicos aumentados de tamaño. Corazón de tamaño normal. Nódulo tiroideo derecho.
Impresión diagnóstica: Control de nódulos pulmonares con disminución de tamaño de 2 de ellos. Aumento de tamaño de nódulo pulmonar en el lóbulo superior derecho. El resto no presenta variaciones